TC DE TÓRAX

ANTECEDENTES:
Alteración de LDH.

DESCRIPCIÓN DE HALLAZGOS:
Tráquea y bronquios permeables, y calibre normal. Parénquima pulmonar sin focos de condensación ni nódulos sospechosos. No se observa derrame pleural. Grandes vasos del mediastino de trayecto y calibre conservado. Placa de ateroma en el cayado. No se observan defectos de llene en el territorio vascular que sugieran trombos. Corazón de tamaño normal. No se observan linfonodos mediastínicos o hiliares aumentados de tamaño. No se observan adenopatías cervicales y/o axilares. No se identifican lesiones óseas.

IMPRESIÓN:
Examen sin hallazgos significativos.